Informe de TC de tórax
Descripción de hallazgos: Árbol tráqueo-bronquial principal permeable. Pulmones bien insuflados, sin imágenes de condensación ni nódulos. No se observa derrame pleural. No se observa linfonodos mediastínicos aumentados de tamaño. Grandes vasos mediastínicos de trayecto y calibre normal. Corazón de tamaño normal. La cúpula diafragmática izquierda se identifica muy adelgazada hacia medial, con defecto de 14 mm a través del cual asciende tejido adiposo.
Impresión diagnóstica: Hernia diafragmática izquierda con contenido adiposo.